TC de tórax
Descripción de hallazgos: Vía aérea central permeable. No identifico focos de condensación ni nódulos pulmonares sospechosos. Moderado retículo bilateral de distribución predominante periférica subpleural, más abundante hacia las bases pulmonares y también algo mayor en el segmento posterior del lóbulo superior derecho. Se asocian tenues opacidades en vidrio esmerilado, numerosas bronquiolectasias y bronquiectasias cilíndricas y algunos quistes aéreos de similar distribución. Tronco de la arteria pulmonar de 28 mm. Aorta torácica de calibre conservado con extensas calcificaciones en aorta descendente. Corazón de tamaño normal. Pericardio fino, sin derrame. No se observa derrame pleural. Adenopatía paratraqueal inferior derecha de 15 mm. Los restantes linfonodos mediastínicos son menores de 10 mm. Esqueleto torácico sin lesiones agresivas evidentes. En segmentos visibles del abdomen se identifica un cálculo parcialmente calcificado en vesícula biliar.
Impresión diagnóstica: Enfermedad pulmonar difusa con elementos de fibrosis, con patrón compatible con UIP. Leve ateromatosis cálcica aórtica. Colecistolitiasis.